Hallazgos: Con respecto a estudio previo ha aumentado el derrame pleural, lo que determina un mayor grado de atelectasia pasiva, que actualmente compromete la totalidad de ambos lóbulos inferiores, lo que limita la evaluación del parénquima pulmonar, en estas condiciones se reconoce que los focos nodulares de consolidación en ambos lóbulo superiores y língula persisten y en su interior se advierte zonas de cavitación central que no eran evidentes en estudio previo. No se reconoce focos nuevos nodulares, pero en el segmento medial del lóbulo medio hay opacidades en árbol en brote con aspecto de bronquiolitis que no eran evidentes en el estudio precedente. El corazón y los grandes vasos del mediastino son de calibre y trayecto normales. Sonda enteral por esófago torácico con extremo dirigido al abdomen. Tubo traqueal bien posicionado. Varias fracturas costales derechas, parcialmente consolidadas. Resto sin variación significativa.
Impresión: Control de aspergilosis pulmonar, que muestra aumento del derrame pleural bilateral y la atelectasia pasiva de los lóbulos inferiores, persistencia de las opacidades pulmonares nodulares, las cuales se han cavitado, y aparición de un foco de bronquiolitis en el lóbulo medio.